Tomografía computada de tórax
Hallazgos: Árbol traqueo-bronquial principal permeable. No observo focos de condensación. No observo nódulos de aspecto sospechoso. No observo engrosamiento ni derrame pleural. Corazón de tamaño normal. No observo derrame pericárdico. Grandes vasos mediastínicos de trayecto y calibre normales. No observo linfonodos mediastínicos ni hiliares aumentados de tamaño. Tiroides de aspecto normal. Esqueleto torácico sin lesiones traumáticas ni infiltrativas evidentes. Deformidad de la pared torácica inferior, con solevantamiento del esternón a nivel de la unión del cuerpo esternal con la apófisis xifoides, con una distancia de 18,4 cm entre el punto más anterior del esternón y el cuerpo vertebral de T12 y una leve inclinación de 16° de la apófisis xifoides hacia la izquierda respecto del plano horizontal.
Impresión: Pectus carinatum inferior.